Informe de TC de tórax

Hallazgos:
Tubo traqueal bien posicionado. Vía aérea central permeable. Focos de condensación y en vidrio esmerilado en el segmento posterior de lóbulo superior derecho y algunos focos más pequeños peribronquiales en lóbulo medio. Imágenes de condensación atelectasia en ambos lóbulos inferiores. En los segmentos superior y lateral del lóbulo inferior derecho se observan algunas áreas de menor densidad en vidrio esmerilado en el espesor de imágenes de condensación. Trazas de enfisema pulmonar. Leve derrame pleural bilateral. Pericardio fino, sin derrame. Corazón de tamaño conservado. Calcificaciones en vasos coronarios. Grandes vasos mediastínicos de calibre normal. Tronco de la arteria pulmonar de 28 mm. Calcificaciones en aorta y troncos vasculares supraaórticos. Vías venosas yugular derecha y subclavia izquierda, con extremos distales en vena cava superior y aurícula derecha respectivamente. Adenopatías paratraqueales inferiores izquierdas e hiliares derechas de hasta 13 mm. Esqueleto torácico sin lesiones agresivas evidentes. Sonda enteral cursando con esófago torácico, con extremo distal infradiafragmático. Signos de daño hepático crónico, esplenomegalia, ascitis y varices esofágicas.

Impresión:
Focos de condensación y en vidrio esmerilado peribronquiales en campo pulmonar derecho, de aspecto inflamatorio infeccioso. Atelectasias en ambos lóbulos inferiores. Imagen de condensación con áreas de menor densidad central en lóbulo inferior derecho, que se sugiere controlar de estimase necesario con angio TAC. Derrame pleural bilateral. Adenopatías mediastínicas. Ateromatosis aortocoronaria y de vasos supraaórticos. Daño hepático crónico con signos de hipertensión portal caracterizados por esplenomegalia, ascitis y varices esofágicas.